Tomografía computada de tórax
Descripción de hallazgos: Examen técnicamente adecuado, con buena opacificación de la arteria pulmonar y sus ramas. No se observan defectos de llene en el árbol arterial pulmonar compatibles con trombos. Tronco de la arteria pulmonar de 28 mm de diámetro. Cámaras cardiacas de tamaño conservado, con relación VD/VI < 1. Ateromatosis coronaria calcificada. Pericardio sin alteraciones. Moderada ateromatosis calcificada de la aorta descendente, arco aórtico y vasos supraaórticos. Numerosas adenopatías hiliares derechas y mediastínicas con centro hipodenso de hasta 17 mm en su eje menor en el hilio derecho. Derrame pleural laminar derecho. Árbol traqueo-bronquial principal permeable. Gran masa central del lóbulo superior derecho, al delimitada, asociado a atelectasia completa del lóbulo ipsilateral. Dentro de la condensación se identifica un área mal delimitada que no realza tras el uso de contraste que podría corresponder a un foco de necrosis. Además se identifican algunos nódulos centrolobulillares en lóbulo superior derecho de aspecto inflamatorio infeccioso. Esqueleto torácico sin lesiones.
Impresión: Masa central que determina atelectasia del lóbulo superior derecho asociado numerosas adenopatías mediastínicas e hiliares ipsilaterales, sugerente de corresponder a compromiso neoplásico. Nódulos centrolobulillares en lóbulo medio, de aspecto inflamatorio-infeccioso. Derrame pleural laminar derecho. Ateromatosis cálcica aórtica, de vasos supraaórticos y coronaria.